Informe de TC de tórax
Hallazgos: Examen técnicamente adecuado, con buena opacificación de la arteria pulmonar y sus ramas. No se observan defectos de llene en el árbol arterial pulmonar compatibles con trombos. Tronco de la arteria pulmonar de 30 mm de diámetro. Cámaras cardiacas de tamaño conservado, con relación VD/VI < 1. Grandes vasos mediastínicos sin alteraciones. No se observan linfonodos mediastínicos aumentados de tamaño. Árbol traqueo-bronquial principal permeable. Atelectasia parcial del lóbulo inferior izquierdo. Leve derrame pleural bilateral, mayor a izquierda, de contornos convexos a derecha. Pericardio sin alteraciones. Ateromatosis aorto-coronaria. Gran hernia hiatal paraesofágica, con fondo y cuerpo gástrico intratorácico. Cambios degenerativos del esqueleto torácico. Incidentalemente, se observan signos de nefropatía crónica bilateral.
Impresión: Examen sin evidencias de tromboembolismo pulmonar. Arteria pulmonar prominente , correlacionar con ecocardio. Atelectasia parcial del lóbulo inferior izquierdo. Leve derrame pleural bilateral, mayor a izquierda, con signos de organización a derecha. Ateromatosis aorto-coronaria. Gran hernia hiatal paraesofágica, con fondo y cuerpo gástrico intratorácico. Signos de nefropatía crónica bilateral.